Informe de TC de tórax
Hallazgos: Examen técnicamente adecuado, con buena opacificación de la arteria pulmonar y sus ramas. No se observan defectos de llene en el árbol arterial pulmonar compatibles con trombos. Tronco de la arteria pulmonar de 23 mm de diámetro. Cámaras cardiacas de tamaño conservado, con relación VD/VI < 1. Restantes grandes vasos mediastínicos sin alteraciones. Cateter con reservorio en hemitórax superior derecho, con extremo distal en vena cava superior. No se observan linfonodos mediastínicos aumentados de tamaño. Derrame pleural bilateral. A derecha con algunas burbujas de gas y de contornos convexos, de menor cuantía que en examen previo. Se han retirado tubos de pleurostomía. A izquierda, también es de menor cuantía respecto a exmane previo, sin signos de organización. Ascenso gástrico con sonda enteral con extremo distal infradiafragmático, se ha instalado una prótesis esofágica en tercio proximal y medio. No se observan colecciones a nivel del mediastino. Clips quirúrgicos paraorticos. Drenaje tipo Jackson Pratt, paraesofágico izquierdo, sin cambios. Árbol traqueo-bronquial principal permeable. Pulmones hipoinsuflados. Focos parcheados de vidrio esmerilado en bases pulmonares, que podrían estar en contexto de hipoinsuflación. Atelectasias pasivas en lóbulos inferiores, de menor magnitud. Esqueleto torácico sin lesiones evidentes.
Impresión: Examen sin evidencias de tromboembolismo pulmonar. Hidroneumotorax loculado derecho de menor magnitud. Derrame pleural izquierdo de leve cuantía. Prótesis esofágica in situ.